TC de tórax
Hallazgos: Vía aérea principal permeable. Derrame pleural bilateral leve a moderado. Cisura de la vena ácigos, como variante anatómica. Engrosamiento septal liso pulmonar bilateral asociado a algunas opacidades peribroncovasculares en vidrio esmerilado en lóbulos superiores. No se observa focos de condensación. Atelectasia parcial de los lóbulos inferiores. Leve enfisema pulmonar paraseptal. Catéter central periférico izquierdo con extremo distal en aurícula derecha. Aumento de tamaño de la glándula tiroides. El tronco de la arteria pulmonar mide 30 mm. Calcificaciones parietales aórticas. Corazón de tamaño normal, mínimo derrame pericárdico. Calcificaciones coronarias. No se observaron linfonodos mayores de 10 mm. Sin lesiones óseas de carácter agresivo. Pequeña hernia diafragmática anterior con contenido adiposo, sin signos de complicación.
Impresión: Signos de edema pulmonar. Leve a moderado derrame pleural bilateral. Ateromatosis aortocoronaria. Leve enfisema pulmonar. Bocio difuso.